Informe de TC de tórax
Hallazgos: Se logra adecuado contraste a nivel de la arteria pulmonar y ramas segmentarias. No se observan defectos de llene sugerentes de trombos visualizados en examen previo. Arteria pulmonar a nivel de la bifurcación de calibre normal, sin calcificaciones parietales. Cámaras cardiacas de tamaño normal, sin desviación de septo y con relación VD/VI menor a 1. No se observa patrón de atenuación en mosaico ni dilatación de arterias bronquiales. Densidades reticulares hacia las bases sugerentes de fibrosis inespecífica. Imagen quística de 11 mm en segmento lateral del lóbulo medio derecho. Nodulo sólido de 4 mm, adosado, en el segmento basal lateral del lóbulo inferior izquierdo. Árbol traqueo-bronquial permeable. Grandes vasos mediastínicos de trayecto y calibre normal. Ateromatosis cálcica aórtica. No se observa derrame pleural. No se observa linfonodos mediastínicos aumentados de tamaño.
Impresión diagnóstica: Examen negativo para tromboembolismo pulmonar.